Tomografía computada de tórax

Hallazgos:
Se logra adecuado contraste a nivel de arteria pulmonar y ramas segmentarias. No se observan defectos de llene sugerentes de trombos. Arteria pulmonar de calibre normal a nivel de la bifurcación. Cámaras cardiacas aumentadas de tamaño, sin desviación de septo y con relación VD/VI menor a 1. Grandes vasos mediastínicos de calibre normal. Calcificaciones parietales aórticas y coronarias. Árbol tráqueo-bronquial principal permeable. Pulmones hipoinsuflados, sin imágenes de condensación. Derrame pleural bilateral de leve cuantía. No se observa linfonodos mediastínicos aumentados de tamaño. Ascenso de parte del fondo gástrico a la cavidad torácica. Suturas esternales indemnes.

Impresión:
Examen sin evidencias de tromboembolismo pulmonar. Leve derrame pleural bilateral Cardiomegalia global. Hernia hiatal por deslizamiento